Tomografía computada de tórax
Hallazgos: Árbol traqueobronquial principal permeable. Alteración de la arquitectura pulmonar caracterizada por opacidades reticulares y en vidrio esmerilado , bronquiectasias por tracción, líneas y bandas subpleurales retractiles, quistes aislados, ni alteraciones están presentes tanto peribroncovascular como en la periferia, y predominan en las bases, no hay panalización. No se observan nódulos sospechosos evidentes. Superficies pleurales y pericardio sin alteraciones. Corazón de tamaño normal. Placas calcificadas coronarias. Dilatación del tronco de arteria pulmonar a 34 mm, la aorta ascendente mide 28 mm. Placas calcificadas en aorta y tronco braquiocefálico. No se observan linfonodos mediastínicos ni hiliares mayores de 10 mm. Tiroides levemente aumentada de tamaño, mide 8 mm en su itsmo. Esqueleto torácico sin lesiones de aspecto infiltrativo o destructivo. Acentuados sindesmofitos y calcificación del ligamento longitudinal anterior de columna dorsal.
Impresión: Control de neumonía COVID 19, que muestra opacidad residual significativa en vidrio esmerilado, elementos de organización, y distorsión de la arquitectura pulmonar con fibrosis. Signos de hipertensión pulmonar. Ateromatosis calcificada aortocoronaria. Bocio.